Descripción de hallazgos: Árbol tráqueo-bronquial principal permeable. Pulmón derecho de menor volumen que su contralateral secundario a ascenso diafragmático derecho Se observa una condensación del lóbulo inferior derecho y lóbulo medio, con broncograma aéreo. Existe leve neumotórax en el hemitórax derecho. No se observa derrame pleural. Grandes vasos mediastínicos de trayecto y calibre normal. Corazón de tamaño normal. No se observa linfonodos mediastínicos aumentados de tamaño. Múltiples fracturas costales de arco posterior, a derecha desde la tercera a la décima costilla. .
Impresión: Pequeño neumotórax derecho. Fracturas costales múltiples. Condensación del lobulo inferior derecho y medio, compatible con neumonia.